Hallazgos:
Vía aérea principal permeable. No se observa imágenes de condensación. Bandas atelectásicas en los lóbulos inferiores. Nódulo pulmonar de 4 mm en segmento basal posterior del lóbulo inferior derecho. No se observa derrame pleural ni neumotórax. Grandes vasos mediastínicos de trayecto y calibre conservados. Numerosas placas de ateromas calcificadas parietales aórticas, predominantemente a nivel del cayado. Aorta ascendente de calibre normal, con calcificación leve. Corazón de tamaño normal. Extensas calcificaciones en arterias coronarias. Linfonodos mediastínicos menores de 10 mm.

Impresión:
Nódulos pulmonar derecho de naturaleza indeterminada. Ateromatosis cálcica aórtica y de arterias coronarias.